Descripción de hallazgos:
Tráquea y bronquios permeables. Imágenes nodulares en pulmón derecho, ninguno mayor de 4 mm, sin cambios. No se observa focos de condensación. Superficies pleurales y pericardio normales, sin derrame. Grandes vasos del mediastino y corazón sin cambios. No se observa adenopatías mediastínicas ni hiliares. Estructura ósea sin lesiones infiltrativas. Reservorio de QT en región pectoral derecha, con extremo insinuado en aurícula derecha.

Impresión:
Pequeño nódulos derechos, estables en tamaño.